Informe de TC de tórax

Hallazgos:
Árbol traqueo -bronquial principal permeable. No se observan imágenes de condensación. No se identifican nódulos pulmonares sospechosos. Tenues opacidades en vidrio esmerilado subpleurales en el segmento superior del lóbulo inferior derecho. Pericardio sin alteraciones. No se observa derrame pleural. Grandes vasos mediastínicos de calibre y trayecto conservados. Placas ateromatosas hipodensas en aorta, con escasas calcificaciones. Corazón de tamaño normal. Calcificaciones en vasos coronarios. No se identifican linfonodos mediastínicos ni axilares aumentados de tamaño. Esqueleto torácico sin lesiones de aspecto infiltrativo ni destructivas evidentes.

Impresión diagnóstica:
Examen sin evidencia de diseminación torácica. Tenues opacidades en vidrio esmerilado en lóbulo inferior derecho, de posible origen inflamatorio infeccioso. Ateromatosis aortocoronaria.